Tomografía computada de tórax

Antecedentes clínicos:
Tumor cerebral. Búsqueda de primario.

Hallazgos:
Examen realizado en espiración que determina un patrón heterogéneo de atenuación pulmonar. No se observan focos de condensación. No se observan masas o nódulos pulmonares. Aorta torácica de trayecto y calibre conservado. Arteria pulmonar de calibre del límite de la normalidad, mide 30 mm. Corazón de tamaño normal. No se observan adenopatías mediastínicas o hiliares. Linfonodos cervicales inferiores y axilares normales. Estructura ósea sin lesiones destructivas o infiltrativas.

Impresión:
Examen sin hallazgos sugerentes de enfermedad neoplásica en el tórax.